Informe de TC de tórax

Hallazgos:
Tráquea y bronquios permeables, de calibre normal. Condensación periférica en el lóbulo inferior derecho asociado a leve derrame pleural. No se observa neumotórax. Grandes vasos de trayecto y calibre conservado. Corazón de tamaño normal. Linfonodos hiliares y mediastínicos sin alteraciones. Esquirlas metálicas en la región basal del hemitórax derecho que se proyectan en la región subdiafragmática y se asocian a una fractura de la región póstero-lateral de la décima costilla. No se observa hematoma subcapsular o intraparenquimatoso hepático. Los restos del proyectil se ubican en la región anterior del hemitórax derecho.

Impresión:
Leve derrame pleural derecho y leve condensación basal posterior. Fractura de la décima costilla derecha.